Tomografía computada de tórax

Hallazgos:
Examen técnicamente adecuado, con buena opacificación de la arteria pulmonar y sus ramas. No se observan defectos de llene en el árbol arterial pulmonar compatibles con trombos. Tronco de la arteria pulmonar de 27 mm de diámetro y la arteria pulmonar principal derecha mide 26 mm. Elongación de arterias carótidas comunes. Placas ateromatosas calcificadas en aorta. Dilatación de arterias bronquiales con origen en aorta descendente, que miden hasta 2,5 mm. Restantes grandes vasos mediastínicos de calibre conservado. Corazón aumentado de tamaño, con dilatación auricular derecha. Septo interventricular de disposición normal. No se identifican linfonodos mediastínicos mayores a 10mm. Linfonodo hiliar derecho calcificado, sin cambios. Pericardio sin alteraciones. No se observa derrame pleural. Árbol traqueo-bronquial principal permeable. Tráquea aumentada de calibre con algunas secreciones. Al comparar con estudio previo se observa significativa progresión de la enfermedad pulmonar intersticial fibrosa. En particular han aumentado los elementos de panalización, las extensas bronquiectasias y bronquioloectasias por tracción, así como las opacidades reticulares bilaterales de predominio basal periférico y subpleural. Todos estos cambios descritos son levemente mayores a derecha y en control actual muestran cierto gradiente ápico basal. Se asocia la presencia de vidrio esmerilado, identificando algunas áreas de mayor compromiso en los segmentos basales de ambos lóbulos inferiores y en el segmento superior del lóbulo inferior derecho. También en ambos lóbulos superiores han progresado significativamente las opacidades pleuroparenquimatosas asociadas a bronquiectasias por tracción y enfisema. Bulas apicales bilaterales de hasta 18 y 31 mm a derecha e izquierda respectivamente. No se observan nódulos mayores de 5 mm. Esqueleto torácico sin lesiones traumáticas ni infiltrativas evidentes. Cambios degenerativos en columna dorsal.

Impresión:
Examen sin evidencia de tromboembolismo pulmonar. Significativa progresión de la enfermedad pulmonar intersticial fibrosa, con patrón actual con las características de UIP. Además los hallazgos descritos en lóbulos superiores son sugerentes de fibroelastosis pleuropulmonar, que también muestra signos de progresión. Las áreas parenquimatosas con mayor compromiso de opacidad en vidrio esmerilado descritas, pueden traducir exacerbación de su patología de base o bien sobreinfección agregada. Ateromatosis aórtica. Cardiomegalia, con dilatación aurícula derecha.